Descripción de hallazgos: Vía aérea central permeable. Persiste múltiples nódulos pulmonares compatible con implantes secundarios. Se compara los nódulos del siguiente segmento (medida anterior en paréntesis): · Apicoposterior del lóbulo superior izquierdo: 15 mm. (14 mm). · Língula: 23 mm. (22 mm). · Basal posterior del lóbulo inferior izquierdo: 27 mm (24 mm). · Basal posterior del lóbulo inferior derecho: 17 mm (17 mm ). · Superior del lóbulo inferior derecho: 25 mm (24 mm). No se observan focos de condensación. No se observa derrame pleural ni neumotórax. Corazón y grandes vasos sin cambios. Linfonodos hiliares y mediastínicos de tamaño normal. Reservorio de quimioterapia con catéter con extremo en vena cava superior.
Impresión: Nódulos pulmonares bilaterales compatibles con implantes secundarios con leve incremento de su tamaño.